Tomografía computada de tórax

Hallazgos:
Artefacto de movimiento y examen adquirido en espiración, lo que limita la calidad del estudio. Árbol traqueo-bronquial principal permeable. No se observan imágenes de condensación ni nódulos. Atelectasias subsegmentarias en lóbulos inferiores. Superficies pleurales y pericardio sin alteraciones. Corazón de tamaño normal. Grandes vasos mediastínicos de trayecto y calibre normales. Ateromatosis del arco aórtico, aorta descendente, vasos supraaórticos y arterias coronarias. No se observan linfonodos mediastínicos aumentados de tamaño. Esqueleto torácico sin lesiones agresivas. Espondilosis multisegmentaria y artrosis glenohumeral bilateral.

Impresión diagnóstica:
Atelectasias subsegmentarias en lóbulos inferiores. Ateromatosis aortocoronaria y de vasos supraaórticos.